Antecedentes:
Carcinoma escamoso de pared abdominal.

Hallazgos:
Vía aérea permeable. Leve engrosamiento paredes bronquiales y secreciones en los lóbulos inferiores. No se observan focos de condensación o nódulos sospechosos. Disminución de densidad en la base del hemitórax izquierdo que sugiere atrapamiento aéreo. Leve enfisema pulmonar. Atelectasias basales derechas y pequeñas condensaciones subdiafragmáticas. Pequeña calcificación pleural superior izquierda. Aorta de trayecto y calibre conservado. Placas de ateroma la pared aórtica. Arteria pulmonar de calibre normal. Corazón prominencia del VI. Linfonodos hiliares y mediastínicos de tamaño normal. Estructura ósea sin lesiones destructivas o infiltrativas.

Impresión diagnóstica:
Examen sin evidencia de diseminación en el tórax. Atelectasias basales derechas y pequeñas condensaciones subdiafragmáticas.